TC de tórax

Descripción de hallazgos:
Árbol traqueo bronquial principal permeable, con tubo endotraqueal ingresando por traqueostomía. El extremo distal del tubo se encuentra a 3,3 cm de la carina. Persisten los focos de condensación vistos en examen previo. En el lóbulo inferior derecho se observa un aumento de la extensión de la condensación afectando en forma completa dicho lóbulo. El compromiso del lóbulo medio y del lóbulo inferior izquierdo permanece de similar magnitud. Persisten algunas opacidades mal definidas centrolobulillares en ambos lóbulos superiores de menor cuantía que en examen previo. Leve derrame pleural bilateral de similar cuantía a derecha y algo menor a izquierda. Se ha resuelto el neumotórax laminar izquierdo. Se ha retirado el tubo pleural derecho y permanece el tubo pleural izquierdo con su extremo distal en la región apical. Ya no se observa el catéter venoso central ni la sonda enteral presente en el examen anterior.

Impresión:
Control de neumonia multifocal grave necrotizante. Mayor extensión del foco de condensación del lóbulo inferior derecho. Menor tamaño de las opacidades centrolobulillares en lóbulos superiores compatibles con bronquiolitis. El resto de las condensaciones permanecen sin cambios. Derrame pleural bilateral de leve menor magnitud a izquierda. Resolución del neumotórax izquierdo.